Tomografía computada de tórax

Descripción de hallazgos:
Tráquea y bronquios principales permeables. Engrosamiento difuso de las paredes bronquiales. En el parénquima pulmonar no observo masas, ni nódulos pulmonares. La evaluación está algo limitada por la presencia de artefactos de movimiento. Moderado enfisema de distribución centro acinar y predominio en lóbulos superiores. Bula subpleural basal izquierda. Lesiones pleuro-parenquimatosas calcificadas no mayores de 10 mm. en relación al segmento superior del lóbulo inferior derecho y lóbulo medio. A nivel del mediastino no observo adenopatías. Aorta con extenso compromiso ateromatoso parietal, de calibre normal. La arteria pulmonar de calibre normal. No observo derrame pleural.

Impresión diagnóstica:
Moderado enfisema pulmonar, asociado a alteración difusa de la vía aérea, más probablemente en el contexto de hábito tabáquico. Ateromatosis aórtica.